Hallazgos: Vía aérea principal permeable. No se observa imágenes de condensación. Atelectasias subsegmentarias de lóbulo medio. No se observa derrame pleural ni neumotórax. Grandes vasos mediastínicos de trayecto y calibre normales. No se observa linfonodos mediastínicos ni hiliares mayores de 10 mm. Calcificación de 2 mm en el lecho tiroídeo izquierdo, inespecífica.
Impresión: Examen sin evidencias de diseminación macroscópica torácica de su enfermedad de base.